Tomografía computada de tórax

Hallazgos:
Árbol traqueobronquial principal permeable, con algunas secreciones en bronquio fuente izquierdo. Masas y nódulos pulmonares de aspecto neoplásico del lóbulo inferior izquierdo, en el segmento superior con compromiso cisural de 15 x 40 mm y otra de base pleural posterior de 20 x 25 mm, y cinco en el segmento basal posterior, todas de base pleural sin evidente infiltración de la pared torácica, la mayor de ellas de 25 mm. No observo focos de condensación. Patrón en vidrio esmerilado, engrosamiento intersticial interlobulillar periférico y pequeños quistes en segmentos basales posteriores de los lóbulos inferiores. Enfisema pulmonar centroacinar y paraseptal en lóbulos superiores. Adenopatías hiliares derechas y mediastínicas subcarinales, paratraqueales inferiores derechas e izquierdas, paraaórticas y subaórticas, prevasculares y paratraqueales superiores derechas, la mayor de ellas en posición paraaórtica, con centro hipodenso de aspecto necrótico mide 30 mm de diámetro menor. Superficie pleural derecha y pericardio sin alteraciones significativas. Corazón de tamaño normal. Grandes vasos mediastínicos de trayecto y calibre normal. Ateromatosis de arteria coronaria izquierda. Esqueleto torácico sin lesiones infiltrativas evidentes. Hernia hiatal por deslizamiento.

Impresión:
Masas y nódulos pulmonares de aspecto neoplásico del lóbulo inferior izquierdo asociado a adenopatías hiliares y mediastínicas. Signos de enfermedad intersticial pulmonar con elementos de fibrosis en segmentos basales posteriores de lóbulos inferiores. Enfisema pulmonar en lóbulos superiores. Ateromatosis de arteria coronaria izquierda.